Informe de TC de tórax

Descripción de hallazgos:
Árbol traqueo-bronquial principal permeable. No se observa imágenes de condensaciones. No se observan nódulos pulmonares sospechosos, hay pequeñas imágenes de impactación mucosa bronquiolar . Fenómenos hipo ventilatoria subpleurales en ambos lóbulos inferiores que revierte parcialmente en posición prono. Superficie pericárdica sin alteraciones. Corazón de tamaño normal. Grandes vasos mediastínicos de trayecto y calibre normales. Reservorio de QT en región pectoral izquierda, con extremo distal del catéter en vena cava superior. No se observa linfonodos mediastínicos aumentados de tamaño. Imágenes hipodensas de entre 4 y 6 mm en los cuerpos vertebrales de T10, T11 y T12 y en el manubrio esternal, inespecíficas, sin cambios significativos respecto a tomografía previa.

Impresión:
Examen sin evidencias de diseminación torácica. Lesiones oseas hipodensas vertebrales y esternales, de naturaleza indeterminada.